Hallazgos: Árbol traqueo-bronquial principal permeable. Engrosamiento difuso de las paredes bronquiales y fenómenos de impactación mucosa de la vía aérea periférica. Leve a moderado enfisema pulmonar de predominio paraseptal. No se observan imágenes de condensación. Nódulos calcificados de 3 mm en segmento anterior del LSD y de 2 mm en el segmento basal anteromedial del lóbulo inferior izquierdo, benignos. No se observa nódulos sospechosos. Bandas atelectásicas bibasales. Superficies pleurales y pericardio sin alteraciones. Corazón de tamaño normal. Grandes vasos mediastínicos de trayecto y calibre normales. Placas calcificadas aorticas y coronarias. No se observan linfonodos mediastínicos mayores de 10 mm en su eje menor. Esqueleto torácico sin lesiones traumáticas ni infiltrativas evidentes.1 Atrofia parenquimatosa y múltiples imágenes calcificadas en el parénquima pancreático. Quistes renales derechos. Calcificación alargada en el seno renal izquierdo, posiblemente vascular.
Impresión: Enfisema pulmonar. Ateromatosis cálcica aórtica y coronaria. Signos de pancreatitis crónica. Quistes renales derechos.